TC DE TÓRAX

HALLAZGOS:
Árbol traqueo-bronquial principal permeable. . Pulmones adecuadamente insuflados, sin imágenes de condensación. Se identifica la presencia de algunas opacidades lineales irregulares subpleurales de predominio en segmentos basales de los lóbulos inferiores, asociado a la presencia de tenue vidrio esmerilado y algunas bronquielectasias. No se aprecian nódulos pulmonares mayores de 4 mm. Superficies pleurales y pericardio sin alteraciones. Corazón de tamaño normal. Grandes vasos mediastínicos de trayecto y calibre normales. No se observan linfonodos mediastínicos mayores de 10 mm. Esqueleto torácico sin lesiones infiltrativas evidentes. Placas y tornillos de fijación de en cuerpos vertebrales dorsales. Pequeña hernia hiatal. Engrosamiento parietal esofágico difuso con paredes hipercaptantes y aumento atenuación del tejido adiposo periesofágico. Asocia la presencia de algunas adenopatías adyacentes de hasta 8 mm. Glándula tiroides aumentada de tamaño, con nódulos bilaterales de hasta 21 mm.

IMPRESIÓN:
Signos de esofagitis de aspecto inflamatorio, asociado a la presencia adenopatías periesofágicas, posiblemente reactivas. Pequeña hernia hiatal. Nódulos tiroideos bilaterales. Opacidades lineales irregulares y en vidrio esmerilado de distribución subpleural y predominio en bases pulmonares, inespecíficas.